Informe de TC de tórax

Hallazgos:
Tráquea y bronquios principales permeables y de calibre normal. Engrosamiento de paredes bronquiales de las regiones centrales de ambos pulmones. Pequeño traqueocele. Leve compromiso enfisematomoso centro lobulillar visualizado en las regiones superiores de ambos pulmones. No se observan focos de condensación. Granulomas calcificados en el pulmón derecho, el mayor de ellos de 5 mm ubicado en el segmento apical del lóbulo superior. Adyacente a este hay otro granuloma calcificado de 4 mm. Opacidad nodular en el segmento posterior del lóbulo inferior izquierdo de 9 mm de diámetro, peribronquial. No se observan focos de condensación ni derrame pleural. Corazón aumentado de tamaño. Grandes vasos de configuración y calibre conservado. Ateromatosis aórtica. No se observan linfonodos hiliares o mediastínicos aumentados de tamaño. Glándulas suprarrenales normales. En el parénquima hepático se observan al menos tres lesiones focales, la mayor de ellas ubicada en el lóbulo izquierdo de 17 mm, por sus características podrían corresponder a hemangiomas. Adenopatía perigástrica de 12 mm.

Impresión:
Leve enfisema pulmonar. Granulomas pulmonares calcificados, sin significado patológico actual. Opacidad nodular basal izquierda de naturaleza indeterminada. Cardiomegalia. Ateromatosis aórtica. Lesiones focales hepáticas que podrían corresponder a hemangiomas. Adenopatía perigástrica aislada.